Informe de TC de tórax

Hallazgos:
Árbol traqueo bronquial principal permeable. Parénquima pulmonar sin imágenes de condensación. El nódulo de 10 mm del LSI que apareció en Junio 2015 prácticamente ha desparecido, quedando solo una opacidad residual en vidrio esmerilado. Los restantes nódulos pequeños no presentan variación (LSI imagen 56, LID imagen 88). Bandas atelectásicas subsegmentarias basales bilaterales. Corazón de tamaño normal. No se observa derrame pericárdico. Grandes vasos mediastínicos de trayecto y calibre normales. Linfonodos mediastínicos sin cambios. Esqueleto torácico sin evidencias de lesiones óseas destructivas. Cambios degenerativos de columna dorsolumbar.

Impresión diagnóstica:
Remisión casi completa del nódulo del LSI, posiblemente de naturaleza inflamatoria. Pequeños nódulos pulmonares estables en tamaño.